TC de tórax

Hallazgos:
Examen técnicamente adecuado, con buena opacificación de la arteria pulmonar y sus ramas. En examen actual ya no se observan trombos de la rama subsegmentaria basal lateral del lóbulo inferior derecho y de arteria pulmonar izquierda con extensión a rama del segmento ápico posterior del lóbulo superior izquierdo. Tronco de la arteria pulmonar de calibre normal, mide 17 mm. Cámaras cardíacas de tamaño conservado, con relación VD/VI menor a 1. Cambios postquirúrgicos de revascularización miocárdica; con bypass que impresionan permeables en aorta- CD, aorta - circunfleja y LIMA DA. Aorta torácica de calibre normal, presenta algunas placas ateromatosas mixtas en arco y porción descendente. Troncos arteriales supraaórticos elongados. No se aprecian linfonodos mediastínicos aumentados de tamaño. No se observa derrame pleural ni pericárdico. Pericardio adherido a la pared anterior del tórax. Árbol tráqueo-bronquial principal permeable. Pulmones parcialmente insuflados, sin imágenes de condensación ni nódulos sospechosos Tenues opacidades lineales en el aspecto posterior de ambos lóbulos inferiores, posiblemente por decúbito. Esqueleto torácico sin lesiones de aspecto infiltrativo ni destructivo evidentes. Suturas metálicas de esternotomía en línea media.

Impresión:
Estudio actual sin evidencia de trombo embolismo pulmonar. Signos de repermeabilización de los trombos para las ramas de la arteria pulmonar descritos en estudio previo. Resolución del derrame pleural y pericárdico. Enfermedad ateromatosa de vasos coronarios, con revascularización miocárdica. Ateromatosis aórtica.